HALLAZGOS:
Traquea y bronquio principal izquierdo permeable. Grandes vasos mediastínicos de trayecto y calibre normal. Ateromatosis cálcica de la aorta, arteria subclavia y carótida derecha Condensación que compromete todo del lóbulo superior derecho, asociado a engrosamiento reticular intralobulillar y vidrio esmerilado, esto se asocia a masa parahiliar ipsilateral con pequeñas áreas calcificadas visibles en examen previo, sin poder delimitar claramente los bordes de esta masa. Engrosamiento septal y reticular intralobulillar del lóbulo medio e inferior derecho Pequeña área de vidrio esmerilado y condensación en segmento basal lateral del LII. Nódulo de 5 mm en el segmento lateral del lóbulo medio Dos nódulos en el segmento lateral del lóbulo inferior de 3 y 5 mm. Enfisema centrolobulillar bilateral. Leve a moderado derrame pleural derecho Aumento de tamaño de linfonodo paratraqueal superior derecho de 5mm a 9mm actualmente. Corazón de tamaño normal, prótesis vascular en territorio de la arteria descendente anterior. Catéter de quimioterápia con su extremo distal en vena cava superior. Alambres de cerclaje en esternón

IMPRESIÓN:
Condensación del lóbulo superior derecho, Neoplasia parahiliar del LSD de mayor tamaño con respecto a estudio previo Compromiso intersticial sugerente de linfangitis carcinomatosa del lóbulo medio. Derrame pleural derecho, no presente en estudio previo. Nódulos pulmonares de aspecto indeterminado. Aumento de tamaño de linfonodo paratraqueal derecho. Enfisema centrolobulillar bilateral Ateromatosis cálcica de la aorta, arteria subclavia y carótida derecha